TC de tórax
Descripción de hallazgos: Examen limitado por artefacto de movimiento, en estas condiciones. Tráquea y bronquios principales permeables. No se observan focos de condensación pulmonar. Tampoco nódulos pulmonares de aspecto sospechoso. Atelectasias subsegmentarias del lóbulo medio y ambas bases. Leve derrame pleural izquierdo. Corazón de tamaño normal. Pericardio fino. Grandes vasos mediastínicos de trayecto y calibre normal, permeables. No se observan linfonodos mediastínicos ni hiliares mayores de 10 mm. Hernia diafragmática posterior izquierda. Ascenso diafragmático derecho. Hernia hiatal con ascenso de cuerpo fondo gástrico al tórax. Múltiples fracturas costales bilaterales y cambios degenerativos multisegmentarios descritos en tomografía de columna dorsal.
Impresión diagnóstica: Leve derrame pleural izquierdo. Hernia hiatal.